TC DE TÓRAX

HALLAZGOS:
Tráquea y bronquios principales permeables. No se observa focos de condensación. Finas densidades lineales y reticulares periféricas bibasales. Opacidad nodular de 6 mm alargada ubicada en segmento lateral del lóbulo medio (Imagen 92). Cisura accesoria en LSI. Pleuras y pericardio normales. Corazón de tamaño normal. Grandes vasos mediastínicos de trayecto y calibre conservado. Linfonodos mediastínicos e hiliares de tamaño normal. Esqueleto torácico sin lesiones infiltrativas ni traumáticas evidentes.

IMPRESIÓN:
Mínimos cambios fibróticos pulmonares bibasales. Opacidad nodular en LM de naturaleza indeterminada.